INFORME DE TC DE TÓRAX

DESCRIPCIÓN DE HALLAZGOS:
Árbol traqueo bronquial principal de calibre normal y permeable. Volúmenes pulmonares conservados. No se observa imágenes de condensación. Múltiples nódulos pulmonares en ambos campos pulmonares, el mayor de ellos mide aproximadamente 7 mm y se ubica en el segmento posterior del lóbulo superior derecho. Se observan algunas áreas de engrosamiento septal nodular en ambos segmentos basales posteriores de los lóbulos inferiores. No hay derrame pleural ni neumotórax. Corazón de tamaño normal, sin derrame pericárdico. Aorta torácica de calibre normal . Calcificaciones en arterias coronarias. Puentes aortocoronarios. No se observa adenopatías mediastínicas. Imagen esclerótica en el arco posterior de la séptima costilla derecha. Suturas metálicas de estereotomía indemnes. Vesícula biliar con cálculo en su interior.

IMPRESIÓN DIAGNÓSTICA:
Múltiples nódulos pulmonares compatibles con metástasis. Signos sugerentes de linfangitis carcinomatosa. Imagen esclerótica en el arco posterior de la séptima costilla de naturaleza indeterminada, probablemente islote de osteocondensación. Colelitiasis.